Tomografía computada de tórax
Descripción de hallazgos: Tráquea y bronquios fuentes permeables. Grandes vasos mediastínicos de calibre y trayecto conservado. Pulmones bien insuflados. No se observan condensaciones. Los nódulos pulmonares descritos en estudio previo no han presentado cambios. Patrón en mosaico de perfusión difuso bilateral, mayor en lóbulos inferiores, con atrapamiento aéreo en fases espiratorias. Superficies pleurales de características normales. Corazón de tamaño conservado. No se observa linfonodos mediastínicos aumentados de tamaño. Esqueleto sin alteraciones.
Impresión diagnóstica: Nódulos pulmonares bilaterales de aspecto indeterminado, sin cambios respecto a examen previo. Signos de enfermedad de vía aérea pequeña, con zonas de atrapamiento aéreo.